Informe de TC de tórax

Hallazgos:
Examen técnicamente adecuado, con buena opacificación de la arteria pulmonar y sus ramas. No se observan defectos de llene en el árbol arterial pulmonar compatibles con trombos. Tronco de la arteria pulmonar de 22 mm de diámetro. Cámaras cardiacas de tamaño conservado, con relación VD/VI < 1. Grandes vasos mediastínicos sin alteraciones. Placas marginales aórticas calcificadas. No se observan linfonodos mediastínicos aumentados de tamaño. Superficies pleurales y pericardio sin alteraciones. Vía aérea principal permeable. No se identifican focos de condensación ni nódulos pulmonares mayores de 6 mm. Esqueleto torácico sin lesiones traumáticas ni destructivas.

Impresión:
Examen sin evidencias de tromboembolismo pulmonar. Ateromatosis aórtica calcificada.